Descripción de hallazgos:
Tráquea y bronquios principales permeables. No observo masas pulmonares de aspecto sospechosas, ni tampoco evidencia de enfermedad pulmonar intersticial. Nódulo pulmonar calcificado del lóbulo medio. Banda atelectásica basal posterior izquierda. Opacidades retractiles de aspecto cicatricial en ambos vértices pulmonares. Adenopatías calcificadas en el hilio pulmonar izquierdo.

Impresión diagnóstica:
Adenopatías calcificadas en el hilio izquierdo, probablemente secuelas de enfermedad granulomatosa antigua. No observo imágenes sugerentes de lesión neoplásica pulmonar.